TC de tórax
Descripción de hallazgos: En el lóbulo inferior izquierdo persisten nódulo de forma irregular, que mide 5,4 x 6,3 mm, lo que representa estabilidad con respecto a estudio previo. Varios nódulos calcificados en lóbulos superiores y lóbulo medio, sin cambios. No observo nuevas lesiones pulmonares. Superficies pleurales normales, sin derrame pleural. Corazón y vasos mediastino de calibre y trayecto normal, disminución de la densidad de la sangre, lo que sugiere anemia. En la estructura ósea no se demostró lesiones destructivas.
Impresión: Nódulo pulmonar que no presenta variaciones significativas respecto a estudio precedente, se sugiere mantener en control. Signos tomográficos de anemia.